Descripción de hallazgos: Vía aérea principal permeable. Retículo intralobulillar y panal de distribución periférica con gradiente ápico-basal asociadas a bronquiectasias y bronquiolectasias por tracción. No se observa focos de condensación ni nódulos pulmonares sospechosos. Superficie pleural y pericardio sin alteraciones. Leve cardiomegalia. Grandes vasos mediastínicos de trayecto y calibre normal. El tronco de la arteria pulmonar mide 26 mm de diámetro. Ateromatosis cálcica aórtica, en arterias coronarias y en la raíz del tronco braquiocefálico. No se observan linfonodos mediastínicos ni hiliares mayores a 10 mm de diámetro menor. Espondilosis dorsal. No se observan lesiones óseas traumáticas ni destructivas. HALLAZGOS: Enfermedad pulmonar difusa compatible con patrón UIP. Ateromatosis aórtica y en arterias coronarias. Leve cardiomegalia.